Tomografía computada de tórax

Hallazgos:
La raíz aórtica es de morfología tricúspide, observando engrosamiento no calcificado de la comisura anterior izquierda, compatible con fusión de velos. La aorta mide 2.9 cm. a nivel del plano valvular, 4.8 cm. a nivel de los senos de Valsalva y 3.3 cm. en la unión sinotubular, La aorta ascendente alcanza un diámetro máximo de 3.8 cm., a nivel de istmo mide 2.7 cm. y en la unión tóraco abdominal 2.2 cm. No se observan imágenes endoluminales ni engrosamientos parietales de la aorta. Las arterias coronarias tienen origen normotopico. Corazón de tamaño normal. Arteria pulmonar permeable y de calibre normal. No observo alteraciones del parénquima pulmonar, la tráquea y los bronquios principales se observan permeables. El esófago torácico de características tomográficas normales.

Impresión diagnóstica:
Aorta bicúspide funcional por fusión de velos. Se observa una leve dilatación de la porción sinusal.